Hallazgos:
El tronco de la arteria pulmonar principal mide 33 mm. En la arteria pulmonar izquierda se observa un trombo excentrico con calcificaciones periféricas, de aspecto crónico, que se extiende hacia las ramas del lóbulo inferior, con significativo aumento de tamaño respecto a angioTC del 2011. Disminución significativa del calibre de las arterias para el lóbulo inferior izquierdo.Este trombo obstruye parcialmente la rama para las arterias del lóbulo superior izquierdo. Fibrosis pulmonar avanzada en el pulmón izquierdo. Significativa disminución de volumen, panalización y bronquiectasias por tracción. Pulmón derecho transplantado, con disminución de volumen del lóbulo medio y del lóbulo inferior. Se identifica mínimo neumotórax laminar a nivel basal derecho. Los vasos pulmonares derechos se observan de calibre conservado, identificando el sitio de anastomosis de las arterias pulmonares sin signos de estenosis evidente. No se observa claramente el drenaje venoso del lóbulo inferior derecho. Corazón con dilatación de cavidades derechas.

Impresión:
Tromboembolismo pulmonar crónico izquierdo, de mayor tamaño que exámenes previos, considerar componente agudo sobre crónico Mínimo neumotórax laminar a nivel basal derecho. Fibrosis pulmonar izquierda. Signos de hipertensión pulmonar y sobrecarga de cavidades derechas.